Tomografía computada de tórax

Hallazgos:
Traquea y bronquios principales permeables. Persisten opacidades reticulares bilaterales, de distribución periférica, asociadas a bronquiectasias por tracción, de similares características y cuantía con respecto a examen del 2011. No observo patrón en panal de abejas. Nódulos pulmonares sin cambios al comparar con examen anterior. Superficies pleurales lisas, sin derrame. Leve dilatación del tronco de la arteria pulmonar, que mide 32mm. Placas de ateroma calcificadas en arco aórtico y arteria coronaria descendente anterior. Corazón de tamaño conservado. Pericardio sin alteraciones. No observo linfonodos mediastínicos ni hiliares mayores de 10 mm. Espondilosis dorsal. Colelitiasis.

Impresión:
Enfermedad pulmonar difusa fibrosa, sin cambios respecto al examen previo. Nódulos pulmonares sólidos bilaterales, algunos nuevos, de aspecto inespecífico. Leve dilatación del tronco de la arteria pulmonar.